Tomografía computada de tórax
Hallazgos: Discreto ascenso del hemidiafragma izquierdo. Tráquea y bronquios fuentes permeables. Contenido hipodenso en los bronquios segmentarios y subsegmentarios del lóbulo inferior derecho, con burbujas de gas en su interior. No se observa focos de condensación ni nódulos pulmonares sospechosos. Atelectasias subsegmentarias en língula y en lóbulos inferiores. No se observa derrame pleural. Tenue opacidad en vidrio esmerilado en el segmento ápico-posterior del lóbulo superior izquierdo, inespecífica. Grandes vasos mediastínicos permeables y de calibre conservado. Corazón de tamaño normal. Calcificaciones en arterias coronarias, aorta torácica y troncos supraaórticos. Linfonodos mediastínicos menores de 10 mm. Esqueleto torácico sin lesiones destructivas.
Impresión: Atelectasias en lóbulos inferiores, con signos de obstrucción bronquial en el lóbulo inferior derecho según lo descrito, posiblemente por secreciones. Ateromatosis aortocoronaria y de troncos supraaórticos.